Informe de TC de tórax

Hallazgos:
Vía aérea principal permeable. El compromiso pulmonar presenta similar distribución de las opacidades en vidrio esmerilado, las que presentan signos sugerentes de organización (aumento de la densidad, disminución de volumen y dilatación de estructuras bronquiales). En el lóbulo medio se han sumado algunos focos de atenuación en vidrio esmerilado. Ha aparecido leve derrame pleural a izquierda. Corazón de tamaño normal. Ateromatosis coronaria. No se observa derrame pericárdico. Persiste la dilatación del tronco de la arteria pulmonar. Fractura del cuerpo vertebral T12, sin cambios. Tiroides levemente aumentada de tamaño, con nódulo calcificado a derecha de 6 mm, sin cambios. Se ha retirado la vía venosa central derecha, y se ha instalado otra a izquierda con su extremo distal en vena innominada. Cicatriz renal izquierda. Litiasis de 2 mm en el tercio superior del riñón derecho, no obstructiva. Quistes renales bilaterales, de similar tamaño. Mayor tamaño de la lesión nodular renal derecha en el tercio superior, mide 33 mm (antes 27 mm), y se acompaña de tenue edema circundante. Moderada hidronefrosis bilateral, de discreta menor magnitud a izquierda.

Impresión diagnóstica:
Extensa neumonía multifocal, con signos de organización (no necesariamente fibrosis). Leve derrame pleural izquierdo. Hidronefrosis bilateral y aumento de tamaño de una lesión renal derecha. Se sugiere estudio dirigido